Informe de TC de tórax

Hallazgos:
Vía aérea central permeable. Pulmones adecuadamente insuflados, sin imagen de condensación. No observo nódulos pulmonares sospechosos, persiste la opacidades nodulares con aspecto de linfonodos en campo pulmonar derecho sin variación. Opacidad lineal hipo ventilatoria en la región posterior de ambos lóbulos inferiores que revierte al adquirir en prono. Tiroides de aspecto multinodular.

Impresión:
Sin evidencia de diseminación torácica.